TC de tórax

Descripción de hallazgos:
Tráquea y bronquios de calibre normal, permeables. No se identifica nódulos pulmonares mayores de 5 mm ni áreas de condensación. No se identifica derrame pleural ni pericárdico. Corazón de tamaño normal. Arteria pulmonar de calibre conservado. Aorta de calibre y trayecto normales. Dilatación de arterias bronquiales desde el arco aórtico y la aorta descendente proximal hasta 3 mm. Reservorio en región pectoral izquierda con extremo distal de catéter en vena cava superior. No se identifica adenopatías en mediastino, hilios ni axilas. Tejido con densidad de partes blandas mal delimitado en el mediastino medio, que no determina efecto de masa sobre las estructuras adyacentes. No se identifica lesiones óseas reactivas. Pequeñas imágenes hipodensas en los cuerpos vertebrales, de aspecto no agresivo.

Impresión diagnóstica:
Tejido de partes blandas mediastínico, posiblemente residual post tratamiento. Dilatación de arterias bronquiales.